TC de tórax
Hallazgos: Aorta torácica de calibre y trayecto conservados en todos sus segmentos. Placas ateromatosas marginales de predominio hipodenso en pared de aorta descendente aórtica y origen de arteria subclavia izquierda. Algunas de estas placas son de superficie irregular en el tercio distal de la aorta torácica. No se observan segmentos estenóticos, dilataciones aneurismáticas, hematomas ni flap de disección. Troncos supraaórticos de calibre normal, permeables. Orígenes del tronco celiaco, arteria mesentérica superior y arterias renales permeables. Tronco de la arteria pulmonar de 25mm de diámetro, sin imágenes de trombos en el árbol arterial pulmonar principal. Corazón de tamaño normal. Linfonodos mediastínicos de tamaño normal. No se observa derrame pleural ni pericárdico. Árbol traqueo-bronquial principal permeable. Pulmones sin imágenes de condensación ni nódulos de aspecto sospechoso. Nódulo tiroideo izquierdo de baja densidad, de 8mm. Pequeño foco esclerótico en el tercer arco costal anterior derecho, inespecífico, de aspecto no agresivo.
Impresión: Ateromatosis aórtica, con algunas placas irregulares en el tercio distal.